TC DE TÓRAX

HALLAZGOS:
Tráquea y bronquios principales permeables. Compromiso pulmonar difuso caracterizado por engrosamiento septal, áreas de incremento en la atenuación en vidrio esmerilado alternadas con áreas regulares de atenuación normal-disminuida (atenuación en mosaico). Opacidades reticulares y escasas bronquiolectasias por tracción corticales en lóbulos inferiores. Atelectasia pasiva dorsal en ambos lóbulo inferiores. Nódulo de 9 mm en el segmento anterior del lóbulo superior derecho y un nódulo de 5 mm en el límite entre el segmento anterior y posterior de este mismo lóbulo. Aumento del diámetro de la arteria pulmonar, a 3.5 cm. Cardiomegalia global. Dilatación de cavidades derechas. Abundantes adenopatías mediastínicas paratraqueales inferiores prevasculares y subcarinales de hasta 15 mm de diámetro menor. Los cortes abdominales muestran aumento del tamaño relativo del lóbulo caudado del hígado y esplenomegalia.

IMPRESIÓN DIAGNÓSTICA:
Signos de edema pulmonar. Cardiomegalia. Abundantes adenopatías mediastínicas. Signos de hipertensión pulmonar. Nódulos pulmonares del lóbulo superior derecho de aspecto indeterminado.